TC de tórax

Hallazgos:
Árbol traqueo-bronquial principal permeable. No se observa imágenes de condensación. Nódulo pulmonar calcificado de 4 mm en segmento superior de lóbulo superior derecho (imagen 63) Numerosos nódulos pulmonares bilaterales (al menos 23), de distintos tamaños y distribuidos al azar. Los de mayor tamaño se ubican en el lóbulo inferior izquierdo y miden 9 mm (imagen 180 y 199) Bula enfisematosa de 11 mm en segmento medial de lóbulo medio. Superficies pleurales y pericardio sin alteraciones. Corazón de tamaño normal. Grandes vasos mediastínicos de trayecto y calibre normales. No se observan linfonodos mediastínicos aumentados de tamaño. Esqueleto torácico sin lesiones traumáticas ni destructivas.

Impresión diagnóstica:
Múltiples nódulos pulmonares sólidos bilaterales compatibles con metástasis. Monorreno izquierdo.